Tomografía computada de tórax

Hallazgos:
Se logra con buena opacificación de la arteria pulmonar y parcial de ramas segmentarias. Tronco de la arteria pulmonar marcadamente dilatada, mide hasta 51 mm de diámetro. Vasos arteriales pulmonares de trayecto tortuoso. Pequeños defectos de llene en ramas para los segmentos basal posterior y basal lateral de ambos lóbulos inferiores. Corazón aumentado de tamaño, con severa dilatación de cavidades derechas. Se observa además engrosamiento de la pared y del trabeculado ventricular derecho. Signos de repermeabilización del foramen oval, reflujo del medio de contraste hacia las venas suprahepáticas y signos de daño hepático crónico. Aorta torácica levemente dilatada en su porción ascendente, alcanza un diámetro de 43 mm, con placas ateromatosas parcialmente calcificadas. Troncos arteriales supraaórticos permeables, con placas parietales calcificadas. No se observan linfonodos mediastínicos aumentados de tamaño. Superficies pleurales y pericardio sin alteraciones. Artefacto de movimiento respiratorio e hipoinsuflación que limita la evaluación parenquimatosa. En este contexto no se identifican imágenes de condensación ni nódulos pulmonares sospechosos. Opacidad nodular subpleural basal izquierda. Atelectasias subsegmentarias bibasales y en lóbulo medio. Engrosamiento septal liso difuso y tenues opacidades en vidrio esmerilado de predominio en lóbulos superiores, de aspecto congestivo. Leve enfisema centroacinar no confluente y paraseptal, mayor en lóbulos superiores. Árbol traqueo-bronquial principal permeable. Engrosamiento bronquial difuso. Esqueleto torácico sin lesiones agresivas evidentes. Línea venosa central derecha, con extremo distal en vena cava superior.

Impresión:
Pequeños defectos de llene en ramas segmentarias de ambos lóbulos inferiores que impresionan corresponder a trombos. Parece menos probable artefacto de flujo. Leve dilatación del tronco la arteria pulmonar y de cavidades derechas, con signos de hipertrofia del VD, lo que sugiere hipertensión pulmonar crónica. Signos de edema pulmonar. Enfisema pulmonar. Leve dilatación y ateromatosis aórtica.